Informe de TC de tórax

Descripción de hallazgos:
Árbol traqueo bronquial principal permeable. No se observan focos de condensación. Han disminuido las opacidades en vidrio esmerilado peribroncovasculares y periféricas, las cuales están distribuidas en forma difusa en ambos campos pulmonares, con predominio en el tercio medio e inferior. Opacidades lineales y reticulares, bronquiectasias y bronquiolectasias por tracción, de predominio periférico. No se observa panal. Tenue patrón de atenuación en mosaico, caracterizado por áreas de menor atenuación con disminución del calibre de los vasos. Nódulo calcificado pulmonar izquierdo de 6 mm, benigno. No se observa derrame pleural ni neumotórax. Placas de ateroma calcificadas en aorta y en la bifurcación del trono arterial braquiocefálico derecho. Disminución del calibre de las venas yugular interna y braquiocefálica izquierdas, sugerente de trombosis crónica, sin cambios. Corazón de tamaño normal. Calcificaciones de arterias coronarias. Linfonodos mediastínicos de tamaño normal. Pequeña hernia hiatal por deslizamiento y hernia diafragmática posterior derecha , no complicada. Aplastamiento vertebral de T6 y L1, sin cambios. Deformidad del tercio proximal del cuerpo esternal, posiblemente secuelar traumática.

Impresión:
Enfermedad pulmonar intersticial difusa, con leves elementos de fibrosis, inconsistente con UIP, con disminución de las opacidades en vidrio esmerilado bilaterales. Signos de trombosis crónica yugular y subclavia izquierda, sin cambios. Resto del examen sin variación.